Informe de TC de tórax
Hallazgos: Árbol tráqueo-bronquial principal permeable. Grandes vasos mediastínicos de calibre y trayecto normales. Pulmones adecuadamente insuflados, sin imágenes de condensación. Pequeño nódulo sólido subpleural en la base del segmento anterior del lóbulo superior derecho, de 4 mm. Severo enfisema centro-lobulillar y paraseptal , heterogéneo, de franco predominio en los lóbulos superiores. No se observa linfonodos mediastínicos aumentados de tamaño. No se observa derrame pleural. Corazón de tamaño normal. No se observa derrame pericárdico. Esqueleto torácico sin alteraciones.
Impresión: Severo enfisema centrolobulillar y paraseptal. Pequeño nódulo pulmonar subpleural en la base del segmento anterior del lóbulo superior derecho, de características indeterminadas.